Tomografía computada de tórax
Antecedentes clínicos: Obs Laringomalacia.
Hallazgos: Tubo traqueal bien situado. Tráquea y bronquios permeables, de calibre normal. No se observan focos de condensación ni nódulos sospechosos. Banda atelectásica basales bilaterales. Luego de la espiración no se observa disminución significativa o colapso de la tráquea, bronquios centrales o segmentarios. No hay evidencia atrapamiento aéreo. Grandes vasos del mediastino trayecto y calibre normal. Corazón de tamaño normal. No se observan linfonodos hiliares o mediastínicos aumentados de tamaño. Pectus excavatum con el índice de Haller de 3.
Impresión: Examen sin hallazgos sugerentes de broncomalacia. Pectus excavatum.